TC DE TÓRAX

DESCRIPCIÓN DE HALLAZGOS:
Árbol traqueo-bronquial principal permeable. Pulmones adecuadamente insuflados, sin imágenes de condensación ni nódulos sospechosos mayores a 4 mm. Pequeño nódulo calcificado, de 3 mm, en la periferia del segmento lateral del lóbulo medio, de aspecto benigno. Escaso enfisema paraseptal en ambos lóbulos superiores y en lóbulo inferior derecho. Superficies pleurales y pericardio sin alteraciones. Corazón de tamaño normal. Grandes vasos mediastínicos de trayecto y calibre normales. Placas de ateroma calcificadas, marginales, en el arco aórtico y en la aorta infrarrenal. No se observan linfonodos mediastínicos aumentados de tamaño. Tiroides aumentada de tamaño, con realce heterogéneo. Esqueleto torácico sin lesiones traumáticas ni infiltrativas evidentes.

IMPRESIÓN:
Examen sin evidencias de diseminación intratorácica de su primario conocido. Escaso enfisema pulmonar. Ateromatosis cálcica aortica. Bocio tiroideo.